Tomografía computada de tórax

Hallazgos:
Vía aérea principal permeable. No se observa focos de condensación. Persiste el compromiso intersticial pulmonar bilateral, caracterizado por opacidades reticulares de predominio periférico y basal, con bronquiectasias y bronquiolectasias por tracción, sin variaciones significativas respecto de estudio previo. No ha aparecido panalización. Actualmente no se observa imagen quística basal posterior en lóbulo inferior derecho. Atelectasia del lóbulo medio, sin cambios. No se observa derrame pleural. Estructuras vasculares del mediastino sin variaciones. Linfonodos mediastínicos e hiliares sin cambios. Reservorio de quimioterapia en pared torácica anterior izquierda con catéter con extremo en vena cava superior.

Impresión:
Enfermedad pulmonar difusa con fibrosis sin variaciones significativas respecto a estudio previo.